Tomografía computada de tórax
Descripción de hallazgos: Vía aérea principal permeable, con algunas secreciones traqueales. Moderado derrame pleural derecho, con acentuado engrosamiento y realce de las hojas pleurales en la región basal, el derrame presenta contornos convexos y algunas burbujas de gas en su interior, determina atelectasia de gran parte de los lóbulos medio e inferior. Leve derrame pleural izquierdo. Leve enfisema pulmonar de predominio paraseptal. Grandes vasos mediastínicos permeables. Dilatación del tronco de la arteria pulmonar, mide 35 mm. Extensas placas de ateroma parcialmente calcificadas aórticas y en troncos supraaórticos, en el arco y la aorta descendente presentan superficie ulcerada. Corazón aumentado de tamaño. Calcificaciones coronarias y del anillo mitral. Signos de cirugía de revascularización miocárdica. Linfonodos cervicales inferiores, paratraqueal inferior izquierdo, mamarias derechas y retrocrural derecho aumentados de tamaño hasta 13 mm. Esternotomía media, con alambres continuos. Estrecho contacto entre la pared anterior del VD y las asas distales.
Impresión: Moderado derrame pleural derecho complicado, con caracteres de exudado. Atelectasia parcial de lóbulos medio e inferior derecho. Leve derrame pleural izquierdo. Dilatación de la arteria pulmonar. Ateromatosis aortocoronaria. Cardiomegalia. Adenopatías cervicales inferiores y mediastínicas.